Informe de TC de tórax

Hallazgos:
Árbol traqueo-bronquial principal permeable. Opacidades en vidrio esmerilado en los segmentos posterior y apical del lóbulo superior derecho. No se observan nódulos sospechosos. Tenue retículo periférico posterior bilateral, probablemente por hipoventilación. Superficies pleurales sin alteraciones. No se observa derrame pleural. Corazón de tamaño normal. Grandes vasos mediastínicos de calibre y trayecto normales. Ateromatosis cálcica aórtica y de vasos supraaórticos. No se observan linfonodos mediastínicos ni hiliares aumentadas de tamaño. Esqueleto torácico sin lesiones de aspecto agresivo. Espondilosis dorsal. Dilatación esofágica difusa, con contenido heterogéneo en su interior. Pequeña hernia hiatal por deslizamiento. Nódulo tiroideo derecho hipodenso de 6 mm.

Impresión:
Opacidad de esmerilado en lóbulo superior derecho, de probable origen inflamatorio - Infeccioso. Hallazgo indeterminado para covid. Correlacionar clinicamente. Hernia hiatal, con dilatación esofágica difusa. Ateromatosis cálcica aórtica de vasos supraaórticos. Espondilosis dorsal. Nódulo tiroideo derecho.